Informe de TC de tórax

Antecedentes:
Síndrome consuntivo en estudio.

Hallazgos:
Vía aérea central principal permeable. No se definan focos de condensación ni nódulos pulmonares de aspecto sospechoso. Grandes vasos mediastínicos de calibre y trayecto conservados. Corazón de tamaño normal. Superficies pleurales y pericardio sin alteraciones. No se observan adenopatías en mediastino en este estudio no contrastado. Esqueleto torácico sin lesiones de aspecto agresivo evidentes.

Impresión:
Examen sin hallazgos patológicos.